Informe de TC de tórax

Descripción de hallazgos:
Examen técnicamente adecuado, con buena opacificación de la arteria pulmonar y sus ramas. No se observan defectos de llene en el árbol arterial pulmonar compatibles con trombos. Tronco de la arteria pulmonar de 25 mm de diámetro. Cámaras cardiacas de tamaño conservado, con relación VD/VI < 1. Arco aórtico bovino. Tenues calcificaciones parietal aórtica marginales y en los segmentos proximales de arterias viscerales abdominales visualizadas en estudio. Grandes vasos mediastínicos sin alteraciones. No se observan linfonodos mediastínicos aumentados de tamaño. No se observa derrame pleural ni pericárdico. Árbol traqueo-bronquial principal permeable. Pulmones adecuadamente levemente hipoinsuflados, sin focos de condensación. Múltiples nódulos calcificados bilaterales, compatibles con granulomas. Cambios por quirúrgicos en segmento lateral del lóbulo medio y segmento anterior del lóbulo superior derecho, en segmento anterior y apicoposterior del lóbulo superior izquierda. Bandas densas de aspecto cicatricial apicales derechas y lingulares. Esqueleto torácico con cambios degenerativos multisegmentarios

Impresión:
Examen negativo para TEP. Cambios post quirúrgicos pulmonares bilaterales según lo descrito. Ateromatosis aórtica y en segmento proximales arterias viscerales abdominales.